Hallazgos:
Vía aérea principal permeable. No han aparecido nódulos sospechosos. Persisten sin cambios el nódulo calcificado del segmento apical del LSD y el linfonodo de la cisura menor de 3 mm. No se observan imágenes de condensación, derrame pleural ni neumotórax. Pequeña calcificación en cúpula del hemidiafragma derecho, sin cambios. Corazón de tamaño normal, sin derrame pericárdico. Grandes vasos mediastínicos de calibre y trayecto normales. No se observa linfonodos mediastínicos aumentados de tamaño. Esqueleto torácico sin lesiones traumáticas ni destructivas.

Impresión diagnóstica:
Examen sin evidencia de diseminación torácica del primario conocido.